Informe de TC de tórax

Hallazgos:
Árbol traqueo-bronquial principal permeable. Engrosamiento de las paredes bronquiales en forma difusa, con múltiples impactaciones mucosas subsegmentarias de predominio en lóbulos inferiores. No se observan imágenes de condensación ni nódulos sospechosos. Pequeñas opacidades aisladas de densidad en vidrio esmerilado en língula inferior. Bandas atelectásicas en língula y lóbulo inferior izquierdo. Pequeño nódulo poligonal pericisural derecho con características linfonodo pulmonar (imagen 180). Superficies pleurales sin alteraciones. Corazón de tamaño normal. Pericardio fino. Grandes vasos mediastínicos de trayecto y calibre normales. No se observan linfonodos mediastínicos ni hiliares aumentados de tamaño. Esqueleto torácico sin lesiones de aspecto agresivo. Fractura consolidada en el tercio medio de la clavícula derecha. Lesión hipodensa de aspecto quístico en el lóbulo hepático derecho, de 12 mm.

Impresión:
Signos de enfermedad de vía aérea pequeña. Pequeña lesión focal hepática, no caracterizable este estudio no contrastado. Fractura antigua clavicular derecha.